INFORME DE TC DE TÓRAX
HALLAZGOS: Árbol traqueo-bronquial principal permeable. Moderado neumotórax derecho secundario a herida penetrante torácica dorsal derecha que determina atelectasia de parte del pulmón derecho. En la base del pulmón derecho también se identifican dos lesiones de aspecto quístico sugerentes de laceración pulmonar. Pulmón izquierdo adecuadamente expandido. No se observa neumotórax a izquierda. No se observa derrame pleural. Superficie pericárdica sin alteraciones. Corazón de tamaño normal. Grandes vasos mediastínicos de trayecto y calibre conservado. No se observa linfonodos mediastínicos mayores de 10 mm de diámetro menor. Moderada cantidad de enfisema de las partes blandas dorsales torácicas derechas. Esqueleto torácico sin lesiones traumáticas ni destructivas evidentes.
IMPRESIÓN: Moderado neumotórax derecho asociado a laceración pulmonar focal, secundarios a herida penetrante cardíaca. Enfisema de las partes blandas de la pared torácica dorsal derecha. (Se notifica vía telefónica a enfermera de urgencia, [NOMBRE], del hallazgo crítico de neumotórax a las 21:45 pm)